TC DE TÓRAX
HALLAZGOS: Artefactos de movimiento. Árbol traqueo-bronquial principal permeable, con secreciones traqueales. Nódulos centrolobulillares y algunos con morfología en árbol en brote en ambos campos pulmonares. Bandas atelectásicas lineales subsegmentarias de predominio en ambas bases pulmonares. Nódulo poligonal que contacta la cisura, de 4 mm, en el segmento superior del lóbulo inferior izquierdo. Nódulos de hasta 3 mm en segmentos basales de ambos lóbulos inferiores. Ateromatosis aórtica, de troncos supra-aórticos y de arterias coronarias. Tronco de la arteria pulmonar de 31 mm. Derrame pleural laminar derecho. Pericardio sin alteraciones. Corazón de tamaño normal. Grandes vasos mediastínicos de trayecto y calibre normales. No se observan linfonodos mediastínicos aumentados de tamaño. Esqueleto torácico sin lesiones traumáticas ni infiltrativas evidentes. En cortes de abdomen superior se observa una masa hipervascular heterógena, con áreas de realce nodular y otras áreas necróticas que ocupa gran parte del lóbulo hepático derecho, mide 133 x 82 mm en su porción visible. Nódulo suprarrenal derecho de 7 mm.
IMPRESIÓN: Masa hepática de naturaleza indeterminada. Signos de bronquiolitis infecciosa. Nódulos pulmonares de naturaleza indeterminada. Ateromatosis aórtica, de troncos supra-aórticos y de arterias coronarias. Dilatación del tronco de la arteria pulmonar. Derrame pleural laminar derecho. Nódulo suprarrenal derecho, indeterminado.